TC de tórax
Antecedentes clínicos: Enfermedad pulmonar intersticial.
Descripción de hallazgos: Tráquea y bronquios permeables, de calibre normal. Leve reticulado subpleural en ambas bases pulmonares, asociado a bronquiectasias por tracción, que puede corresponder a una enfermedad intersticial inicial. No se observan focos de condensación ni nódulos sospechosos. Granulomas calcificados bilaterales. Leves cambios cicatriciales en el lóbulo superior derecho. Superficies pleurales normales, sin derrame. Grandes vasos del mediastino de trayecto y calibre normal. Placas de calcio en la pared aórtica y troncos supra- aórticos. Corazón aumentado de tamaño. Linfonodos hiliares y mediastínicos de tamaño normal. Pequeño quiste hepático. Granulomas esplénicos. Espondilosis dorsal.
Impresión diagnóstica: Cambios fibrosos basales, que puede corresponder a una enfermedad intersticial inicial. Cardiomegalia. Aterosclerosis aórtica.